Tomografía computada de tórax

Descripción de hallazgos:
Se logra adecuado contraste a nivel de arteria pulmonar y ramas segmentarias. Moderado artefacto de movimiento. No se observan defectos de llene sugerentes de trombos. Arteria pulmonar a nivel de la bifurcación de calibre normal. Cámaras cardiacas de tamaño normal, sin desviación de septo y con relación VD/VI menor a 1. Árbol tráqueo-bronquial principal permeable. Grandes vasos mediastínicos de trayecto y calibre normal. Derrame pleural moderado a izquierda, asociado a atelectasia pasiva de lóbulo inferior izquierdo, de similar cuantia a estudio previo. No se observa linfonodos mediastínicos aumentados de tamaño. Cambios postquirúrgicos en pared torácica y escápula izquierda. Colecciones liquidas con burbujas de gas en plano pectoral y axila izquierda. Hematoma en relación a músculos paravertebrales izquierdos sin cambios significativos respecto a examen previo. Múltiples fracturas costales izquierdas.

Impresión:
Examen negativo para tromboembolismo pulmonar. Derrame moderado y atelectasia basal a izquierda. Hematoma en pared torácica. Múltiples fracturas costales.